HALLAZGOS: Árbol tráqueo-bronquial principal permeable. Tubo endotraqueal a 32 mm de la carina. Catéteres venosos centrales periféricos bilaterales con extremos distales en vena cava superior. Arteria pulmonar dilatada, de 37 mm de diámetro. Resto de grandes vasos mediastínicos de trayecto y calibre normal. Atelectasias de los segmentos posteriores lóbulos inferiores y lóbulo superior derecho, de similar extensión. No observo imágenes de condensación ni nódulos. No se observa derrame pleural ni pericárdico. Tampoco adenopatías. Aumento de tamaño del ventrículo derecho. Sonda enteral con extremo distal en fondo gástrico. Esqueleto torácico sin lesiones de aspecto agresivo. Calcificación tiroidea izquierda de 3 mm.
IMPRESIÓN: Signos de hipertensión pulmonar. Atelectasias bilaterales.